TC de tórax
Hallazgos: Árbol traqueo-bronquial principal permeable. Divertículo traqueal de 15 mm. Pulmones adecuadamente insuflados, sin imágenes de condensación. Tenues opacidades micronodulares centrolobulillares en vidrio esmerilado en los lóbulos superiores, algunas confluentes, no presentes en examen previo. Atelectasia subsegmentaria basal derecha. No se identifica nódulos pulmonares sospechosos. Algunos pequeños nódulos bilaterales calcificados, benignos. Superficies pleurales y pericardio sin alteraciones. Corazón de tamaño normal. Ateromatosis de arterias coronarias. Grandes vasos mediastínicos de trayecto y calibre normales. Calcificaciones parietales aórticas y de troncos supraaórticos. No se observa linfonodos mediastínicos aumentados de tamaño. Acuñamiento anterior del cuerpo vertebral de L2, con disminución de altura menor al 25%, similar a estudio previo.
Impresión diagnóstica: Examen sin evidencia de diseminación endotorácica de su patología. Tenues opacidades en vidrio esmerilado en lóbulos superiores, que pudieran ser de origen inflamatorio. Fractura por aplastamiento del cuerpo vertebral de L2. Ateromatosis aórtica y de arterias coronarias.